Descripción de hallazgos: Vía aérea principal permeable. Pulmones bien insuflados, sin imágenes de condensación. Nódulo de 3 mm en el segmento apical del lóbulo superior derecho el cual presenta densidad de nódulo sólido y nódulo paracisural del lóbulo medio, ambos sin cambios. Atelectasia subsegmentaria segmento anterior lóbulo superior derecha. No se observa derrame pleural ni neumotórax. Grandes vasos mediastínicos de trayecto y calibre conservados. La arteria vertebral izquierda nace del arco aórtico como una variante anatómica. Corazón de tamaño conservado. No se observan linfonodos mediastínicos mayores de 10 mm.
Impresión diagnóstica: Pequeños nódulos pulmonares derechos estables.